Informe de TC de tórax
Hallazgos: La tráquea se observa de trayecto y calibre normal, con leve desviación fisiológica a derecha por el arco aórtico. No se observa masas en mediastino. No se observa linfonodos mediastínicos aumentados de tamaño. No se observa focos de condensación ni nódulos sospechosos. Ateromatosis aórtica y de vasos supraaórticos. Pequeña banda atelectásica en língula inferior. Contornos pleurales y pericárdicos conservados. Corazón de tamaño normal. Esqueleto torácico sin lesiones traumáticas ni infiltrativas. Quiste renal izquierdo. Pequeñas lesiones hepáticas focales hipodensas
Impresión diagnóstica: Sin evidencias de desviación o compresión de la tráquea. Ateromatosis aórtica y de vasos supraaórticos. Quiste renal izquierdo. Pequeñas lesiones hepáticas focales hipodensas inespecíficas.